Tomografía computada de tórax

Hallazgos:
Árbol traqueo-bronquial principal permeable. No se identifican imágenes de condensación. Numerosas opacidades nodulares en vidrio esmerilado bilaterales y de distribución al azar que miden entre 3 y 8 mm (a modo de ejemplo en lóbulo superior derecho imágenes 67, 76, 82, 92, 113, en lóbulo medio 175 y 127, en lóbulo inferior derecho 176 y 174, en lóbulo superior izquierdo 55, 90, 95, 99, 119 y en lóbulo inferior izquierdo 116 y 154). Los de mayor tamaño de 8mm se localizan en segmento apicoposterior del lóbulo superior izquierdo (imagen 67) y en segmento basal lateral derecho (imagen 177, visualizado en estudio previo y que no ha variado significativamente de tamaño). En particular una opacidad nodular de 5 mm localizada en la región apical izquierda (imagen 56) presenta componente sólido de 3 mm. Superficies pleurales y pericardio sin alteraciones. Grandes vasos mediastínicos de calibre y trayecto normales. Escasas placas ateromatosas calcificadas en el arco aórtico y arteria subclavia izquierda. Corazón de tamaño normal. No se identifican adenopatías mediastínicas mayores de 10 mm. Esqueleto torácico sin lesiones de aspecto destructivo evidentes.

Impresión:
Múltiples nódulos sub sólidos y nódulo mixto apical izquierdo de naturaleza indeterminada. Se sugiere controlar en 3 a 6 meses. Leve ateromatosis aórtica.